TOMOGRAFÍA COMPUTADA DE TÓRAX

ANTECEDENTES CLÍNICOS:
Daño hepático crónico. Hepatocarcinoma. Estudio de diseminación.

DESCRIPCIÓN DE HALLAZGOS:
Tráquea y bronquios permeables. No se observan focos de condensación o nódulos sospechosos. Opacidades atelectásicas basales bilaterales. Superficies pleurales normales. Aorta torácica y arteria pulmonar de calibre conservado. Corazón de tamaño normal. Linfonodos hiliares y mediastínicos de tamaño normal. Linfonodo paracardíaco levemente aumentado de tamaño, mide 8 mm. Estructura ósea sin lesiones destructivas o infiltrativas.

IMPRESIÓN:
Linfonodo paracardíaco levemente aumentado de tamaño. No se observan otros hallazgos.